Tomografía computada de tórax
Hallazgos: Examen técnicamente adecuado, con buena opacificación de la arteria pulmonar y sus ramas. No se observan defectos de llene en el árbol arterial pulmonar compatibles con trombos. Tronco de la arteria pulmonar de 27 mm de diámetro. Cámaras cardiacas de tamaño conservado, con relación VD/VI < 1. Grandes vasos mediastínicos sin alteraciones. Ateromatosis aortocoronaria y de vasos supraaórticos. No se observan linfonodos mediastínicos aumentados de tamaño. Superficies pleurales y pericardio sin alteraciones. Árbol traqueo-bronquial principal permeable. Pulmones adecuadamente insuflados, sin imágenes de condensación ni nódulos. Atelectasias subsegmentarias de ambos lóbulos inferiores. Esqueleto torácico sin lesiones de aspecto agresivo. En las porciones visibles del abdomen, en el lóbulo hepático derecho, se identifican al menos tres lesiones hipodensas mal definidas de hasta 80 mm, no caracterizables en este estudio no dirigido.
Impresión: Examen sin evidencias de tromboembolismo pulmonar. Ateromatosis aortocoronaria. Lesiones focales hepáticas, según lo descrito.